TC de tórax

Descripción de hallazgos:
Árbol traqueo-bronquial principal permeable. Pulmones adecuadamente insuflados, sin imágenes de condensación. Nódulo pulmonar de 6 mm en segmento basal anteromedial del lóbulo inferior izquierdo (imagen 289, serie 3), de similar tamaño que en estudio previo. Pequeño nódulo de 3 mm en el segmento basal posterior del lóbulo inferior derecho (imagen 343, serie 3), que previamente medía 13 mm. El resto de los nódulos descritos en examen previo ya no se observan. Superficies pleurales y pericardio sin alteraciones. Corazón de tamaño normal. Grandes vasos mediastínicos de trayecto y calibre normales. No se observa linfonodos mediastínicos aumentados de tamaño. Múltiples lesiones líticas de aspecto agresivo en cuerpos vertebrales y esternón, con acuñamiento y resalte cortical de la plataforma superior de T9, hallazgos que no se visualizaban en estudio previo. Reservorio de quimioterapia en región pectoral derecha, con catéter con extremo distal en vena cava superior.

Impresión diagnóstica:
Nódulo pulmonar en lóbulo inferior izquierdo, sin cambios respecto a estudio previo y desaparición de los restantes nódulos pulmonares descritos en examen previo. Lesiones líticas de cuerpos vertebrales y esternón sugerentes de implantes secundarios.